Informe de TC de tórax
Hallazgos: Examen técnicamente adecuado, con buena opacificación de la arteria pulmonar y sus ramas. No se observan defectos de llene en el árbol arterial pulmonar compatibles con trombos. Tronco de la arteria pulmonar de 31 mm de diámetro. Cámaras cardiacas aumentadas de tamaño de forma global. Grandes vasos mediastínicos sin alteraciones. Árbol traqueo-bronquial principal permeable. Disminución de volumen pulmonar de forma bilateral, con extenso compromiso fibrótico de predominio basal y periférico, que impresiona secundario a áreas extensas de enfisema pulmonar de predominio paraseptal, confluentes. En la base izquierda se identifica, en las áreas de parénquima respetadas por el enfisema, algunos focos de relleno alveolar. No se observa derrame pleural. Tampoco linfonodos mediastínicos aumentados de tamaño. Espondilosis dorsal multisegmentaria.
Impresión: Examen sin evidencias de tromboembolismo pulmonar. Enfermedad pulmonar difusa con patron de UIP. Dilatación del tronco de la arteria pulmonar, que puede estar en el contexto de hipertensión pulmonar. Tenue mayor densidad en segmento aical de lobulo inferior zquierda, correlacionr clinicamente. No se puede descartar un foco de condensación inicial sobreagregado.